TC DE TÓRAX
HALLAZGOS: Contraste adecuado de la arteria pulmonar y sus ramas, no se observaron defectos de llenado que sugieran trombos. El tronco arterial pulmonar mide 26 mm. Corazón de tamaño normal, no se observa derrame pericárdico. Catéter central periférico izquierdo con extremo distal en vena innominada y derecho con extremo en vena cava superior. Calcificaciones parietales aórticas. Leve derrame pleural bilateral. No se identificaron adenopatías. Atelectasia - condensación de los segmentos basales de los lóbulos inferiores, de mayor tamaño que en examen previo. Vía aérea principal permeable. Traqueostomía impresiona bien posicionada, extremo distal del tubo a 45 mm de la carina, algunas secreciones en la carina. Opacidades en banda y en vidrio esmerilado de predominio periférico en los lóbulos superiores y lóbulo medio, que muestran discreta disminución. Sin lesiones óseas de carácter agresivo. No se observa neumomediastino ni enfisema de partes blandas.
IMPRESIÓN DIAGNÓSTICA: Sin evidencias de tromboembolismo pulmonar. Aumento de tamaño de las atelectasias - condensaciones bibasales y leve disminución del compromiso en lóbulos superiores. Ateromatosis aórtica.